Tomografía computada de tórax

Descripción de hallazgos:
Árbol traqueo-bronquial principal permeable. No se observa imágenes de condensación. No se observa nódulos pulmonares sospechosos. Superficies pleurales y pericardio sin alteraciones. Corazón de tamaño normal. Grandes vasos mediastínicos de trayecto normal. No se observa linfonodos mediastínicos aumentados de tamaño. Esqueleto torácico sin lesiones traumáticas ni infiltrativas evidentes. Nódulo tiroideo izquierdo parcialmente calcificado de 7 mm. Disminución difusa de la densidad hepática. Colelitiasis.

Impresión diagnóstica:
Pequeño nódulo tiroideo izquierdo. Colelitiasis. Esteatosis hepática difusa.